Tomografía computada de tórax

Descripción de hallazgos:
Árbol traqueo-bronquial principal permeable. Focos de relleno alveolar en los segmentos basales del lóbulo inferior izquierdo. Persiste atelectasia parcial del lóbulo inferior derecho y atelectasias subsegmentarias en lóbulo superior ipsilateral, lóbulo medio y lóbulos inferiores, sin cambios significativos. Pequeño quiste pulmonar en el lóbulo superior derecho, inespecífico, sin cambios. Leve derrame pleural izquierdo. Corazón de tamaño normal. Pericardio sin alteraciones. Grandes vasos mediastínicos de trayecto y calibre normales. Persisten linfonodos cervicales inferiores, paratraqueales derechos, prevasculares y subcarinales, de hasta 14 mm en el eje menor. Llinfonodos axilares bilaterales de hasta 30 mm a izquierda, sin cambios significativos. Esqueleto torácico sin lesiones traumáticas ni infiltrativas evidentes.

Impresión diagnóstica:
Focos de relleno alveolar en el lóbulo inferior izquierdo, que puede estar en contexto de cuadro inflamatorio-infeccioso. Correlacionar con antecedentes clínicos. Atelectasias subsegmentarias bilaterales, sin cambios significativos. Leve derrame pleural izquierdo. Adenopatías mediastínicas y axilares bilaterales.